Hallazgos: Se logra adecuado contraste a nivel de arteria pulmonar y sus ramas segmentarias. Arteria pulmonar de calibre normal, mide hasta 27 mm de diámetro máximo. Se observan defectos de llenado a nivel de la rama para el lóbulo medio, los segmentos basales y para el segmento superior del lóbulo inferior derecho. La relación ventrículo derecho - ventrículo izquierdo es menor a 1 y no se observa desviación del tabique interventricular hacia la izquierda. Aorta torácica y troncos arteriales supra aórticos de calibres normales y permeables. Corazón de tamaño normal, sin derrame pericardico. Árbol tráqueo-bronquial principal de calibre normal y permeable. Extenso derrame pleural izquierdo tabicado, con engrosamiento pleural irregular de la pleura parietal y visceral No se observa neumotórax. No se observa linfonodos mediastínicos mayores a 10 mm. Fracturas consolidadas del 10° y 11° arcos costales izquierdos.
Impresión diagnóstica: Tromboembolismo pulmonar derecho, sin signos de sobrecarga del ventrículo derecho. Extenso derrame pleural izquierdo tabicado, asociado a engrosamiento pleural. Fracturas consolidadas del 10° y 11° arcos costales izquierdos.